Tomografía computada de tórax
Hallazgos: Vía aérea principal permeable con secreciones traqueo bronquiales mayores en bronquio fuente izquierdo y leve engrosamiento parietal. Disminución de volumen del campo pulmonar derecho. Prácticamente se han resuelto las imágenes de condensación multifocales, persistiendo tenues opacidades en vidrio esmerilado y retículo bilateral mayores en la periferia, las cuales también han disminuido en extensión y densidad. Sólo persiste un pequeño foco de relleno alveolar en segmento basal posterior izquierdo, que incluso pudiera ser por atelectasia. Placa pleural derecha calcificada, sin cambios. No se observa derrame pleural VI aumentado de tamaño. Pericardio fino, sin derrame. Calcificación en el plano de la válvula aórtica y en arterias coronarias. Aorta torácica de calibre en el límite normal, en su segmento ascendente mide 40 mm. Calcificaciones en aorta ascendente, del arco aórtico y en aorta descendente. No se observan linfonodos mediastínicos mayores de 10 mm. Algunos linfonodos de tenuemente calcificados. Esqueleto torácico sin lesiones traumáticas ni destructivas.
Impresión: Resolución de las condensaciones multifocales, persistiendo sólo algunas densidades en vidrio esmerilado y reticulares, que también han disminuido significativamente. Ateromatosis aórtica y coronaria.